Informe de TC de tórax
Hallazgos: Se obtiene adecuada opacificación de la arteria pulmonar y sus ramas, no observándose imágenes endoluminales sugerentes de trombos. Tronco de la arteria pulmonar de calibre normal (2.2 cm). Aorta elongada, con múltiples calcificaciones parietales. Arbol traqueo bronquial principal permeable. Se observan pequeñas bandas lineales atelectásicas basales bilaterales, asociado a pequeño foco atelectásico basal derecho. No observo masas pulmonares. No se observa derrame pleural. Corazón de tamaño normal. No se observa derrame pericárdico. Espondilosis dorsal. Hernia hiatal por deslizamiento. Bocio nodular.
Impresión: Examen negativo para TEP. Fenómenos hipoventilatorios bibasales. Enfermedad ateromatosa cálcica de aorta torácica. Hernia hiatal.